Tomografía computada de tórax

Hallazgos:
Aorta torácica de calibre y trayecto conservados en todos sus segmentos. No se observa flap de disección, hematoma intramural ni cambios inflamatorios periaórticos. Orígenes de arterias coronarias y troncos supraaórticos permeables, arteria vertebral izquierda nace del arco aórtico, como variante anatómica. Placas ateromatosa parcialmente calcificadas en arco aórtico, de aspecto vulnerable, no obstructivas. Placas ateromatosas no calcificadas en aorta descendente, no obstructivas. Placa de ateroma no calcificada en el origen del tronco arterial braquiocefálico derecho, no obstructiva. Pequeña dilatación sacular del arco aórtico distal. Medidas de la aorta (en mm): Segmento Medida Anillo valvular aórtico 20 x 27 Porción sinusal 32 x 32 x 34 Unión sino-tubular 31 x 33 Aorta ascendente proximal 32 x 35 Aorta ascendente distal 31 x 33 Arco aórtico transverso 27 x 27 Arco aórtico distal 30 x 33 Istmo 28 x 30 Aorta descendente 23 x 24 Tronco de la arteria pulmonar de 23 mm de diámetro. Corazón aumentado de tamaño a expensas de las cámaras derechas. No visualizo derrame pericárdico. Calcificaciones en arterias coronarias. No se identifican adenopatías mediastínicas ni hiliares. No se visualiza derrame pericárdico. Tráquea y bronquios principales permeables. No se visualiza imágenes de condensación ni nódulos. Enfisema pulmonar paraseptal leve. Tenues densidades micronodulares centrolobulillares periféricas en vidrio esmerilado en los lóbulos superiores, posiblemente bronquiolitis respiratoria relacionada con hábito tabáquico. Esqueleto torácico sin lesiones de aspecto agresivo.

Impresión:
Enfermedad ateromatosa difusa aórtica, con algunas placas de aspecto vulnerable en arco y aorta descendente y pequeño aneurisma sacular en el arco. Lesión de cámaras cardíacas derechas. Ateromatosis coronaria y de troncos supraaórticos. Enfisema pulmonar.